Hallazgos:
Aorta torácica de calibre y trayecto conservados en todos sus segmentos. Presenta placas de ateroma marginales, parcialmente calcificadas, que no determinan estenosis significativa. No se observa flap de disección ni hematoma intramural. Medidas de la aorta: Segmento Medida (mm) Anillo valvular aórtico 19 Porción sinusal 33 Unión sino-tubular 26 Aorta ascendente proximal 34 Aorta ascendente distal 32 Arco aórtico transverso 31 Arco aórtico distal 31 Istmo 29 Aorta descendente 22 Aorta infradiafragmática 22 Aorta a la altura del tronco celíaco 20 Aorta a la altura de la arteria mesentérica superior 21 Aorta a la altura de las arterias renales 16 Aorta infrarrenal 17 Tronco de la arteria pulmonar de 24 mm de diámetro. Vena cava superior e inferior permeables y de calibre conservado. Origen aberrante de arteria subclavia derecha como variante anatómica. Placas de ateroma en troncos supraaórticos. Corazón de tamaño normal. Leve derrame pericárdico. Calcificaciones en arterias coronarias. Linfonodos calcificados hiliares bilaterales y subcarinales. Leve derrame pleural izquierdo con densidad de agua, sin signos de loculación. Árbol traqueo-bronquial principal permeable. Impactaciones mucosas en vía aérea periférica. La lesión bronquiales focales en língula y lóbulo medio con Múltiplea nódulos calcificados de hasta 3 mm en ambos campos pulmonares, benignos. Pequeño nódulo de 3 mm en el segmento basal lateral del lóbulo inferior derecho (imagen 137). Bandas atelectásicas basales izquierdas. No se observan sin imágenes de condensación. Nódulos tiroideos bilaterales. Esqueleto torácico sin lesiones infiltrativas. Secuelas de fracturas costales anteriores izquierdas.

Impresión:
Ateromatosis aórtica, de troncos supraaórticos y coronaria. Leve derrame pleural izquierdo. Leve derrame pericárdico. Pequeño nódulo pulmonar derecho de naturaleza indeterminada. Nódulos tiroideos bilaterales.